Informe de TC de tórax
Descripción de hallazgos: Se obtiene contraste adecuado de la arteria pulmonar y sus ramas. No se observa artefactos de movimiento. El tronco de la arteria pulmonar se observa de calibre normal (2,4 cm). Se observa imagen de trombo parcialmente obstructivo en tronco anterior y rama interlobar derecha, extendiéndose hacia ramas segmentarias basales y del lobulo medio. En arteria interlobar izquierda se observa imagen de trombo parcialmente obstructivo, comprometiendo segmentos basales del lobulo inferior y apicoposterior del superior. Camaras cardiacas de tamaño normal. Relación VD/VI menor a 1. Pulmones bien insuflados, sin sombras de condensación. Nódulo de 5 mm en el segmento superior del lóbulo inferior izquierdo, en contacto con la pleura. Nodulo de 4 mm en el segmento apical del lobulo superior derecho. Dos nodulos de 5 y 6 mm de diámetro con atenuación en vidrio esmerilado en el segmento anterior del lobulo superior derecho. Imágenes de enfisema centrolobulillar No se observa derrame pleural. No se observa linfonodos mediastínicos aumentados de tamaño. Árbol tráqueo-bronquial principal permeable.
Impresión diagnóstica: Tromboembolia pulmonar bilateral, sin signos de sobrecarga ventricular derecha. Enfisema pulmonar. Nodulos pulmonares de naturaleza indeterminada. Se sugiere control.